TC de tórax

Hallazgos:
Vía aérea central permeable. Cicatrices lineales con material de sutura en ambos lóbulos inferiores. Múltiples nódulos pulmonares irregulares y de predominio subpleural, que en su mayor parte no eran evidentes en estudio previo, a modo de ejemplo nódulos en lóbulo inferior derecho de 7 mm (imagen 222 y de 10 mm (imagen 184). Algunas opacidades nodulares presentes en el estudio previo se han resuelto, p.ej. la región peribronquial de los segmentos basales del lóbulo inferior izquierdo. Algunos nódulos permanecen estables, a modo ejemplo un nódulo irregular paracisural de 7 mm a derecha (imagen 194). No hay derrame pleural ni pericárdico. Corazón y vasos mediastínicos de calibre y trayecto normal, calcificaciones ganglionares mediastínicas subcarinales. No hay lesión ósea destructiva torácica. Calcificación coronaria moderada-severa.

Impresión diagnóstica:
Nódulos pulmonares de naturaleza indeterminada, de comportamiento variable, con aparición de múltiples nódulos, resolución de otros, y algunos que permanecen estables. Ateromatosis coronaria.